TOMOGRAFÍA COMPUTADA DE TÓRAX
HALLAZGOS: Árbol traqueo-bronquial principal permeable. No se observa imágenes de condensación. Nódulo pulmonar en segmento medial de lóbulo medio derecho de 3 mm, sin variación respecto a examen anterior. No se observa otros nódulos mayores a 4 mm. Pequeña área de enfisema centrolobulillar en ápice izquierdo. Superficies pleurales y pericárdicas sin alteraciones. Corazón de tamaño normal. Grandes vasos mediastínicos de calibre y trayecto normales. Aorta con algunas placas parietales hipodensas y otras calcificadas. Persiste disminución de calibre de la vena cava superior intrapericárdica, sin cambios. Catéter yugular derecho con extremo distal en vena cava superior. No se observa linfonodos mediastínicos aumentados de tamaño. Espondilosis dorsal, no se observa lesiones traumáticas ni infiltrativas.
IMPRESIÓN: Pequeño nódulo de lóbulo medio sin cambios respecto a examen previo. Mínimo enfisema pulmonar izquierdo. Ateromatosis aórtica.